Tomografía computada de tórax

Hallazgos:
Árbol tráqueo-bronquial principal de calibre normal y permeable. Pulmones bien insuflados. Persisten sin variaciones nódulos pulmonares bilaterales. En el segmento basal posterior del lóbulo inferior derecho persiste una opacidad de ocupación del espacio aéreo y banda atelectásica subsegmentaria con confluencia de las estructuras broncovasculares, sin cambios significativos. Persiste atelectasia subsegmentaria a nivel de la língula. No hay derrame pleural ni neumotórax. Corazón de tamaño normal, sin derrame pericardico. No se observa linfonodos mediastínicos mayores a 10 mm.

Impresión:
Nódulos pulmonares bilaterales, sin cambios significativos respecto a estudio previo. Persiste la opacidad de ocupación del espacio aéreo basal derecho. Se sugiere considerar estudio histológico. Banda atelectásica basal izquierda.